Tomografía computada de tórax

Descripción de hallazgos:
Adecuado contraste de la arteria pulmonar y sus ramas principales. No se observa defectos de llene sugerentes de trombos. Tronco arterial pulmonar de calibre normal. Corazón de tamaño normal. No se observa derrame pericárdico. Aorta torácica de calibre normal. Linfonodos mediastínicos de tamaño normal. Derrame pleural laminar derecho y leve a izquierda. Vía aérea principal permeable. No se observa focos de condensación. Pequeño nódulo en el lóbulo medio, sin cambios. Muy tenue vidrio esmerilado bilateral difuso, inespecífico. Atelectasias bibasales. Esqueleto torácico sin lesiones traumáticas ni destructivas.

Impresión:
Sin evidencias de tromboembolismo pulmonar.